TC de tórax

Hallazgos:
Árbol traqueal y bronquial principal permeable. Tubo endotraqueal a nivel de la carina. Condensación y atelectasia parcial de lóbulo inferior izquierdo, de mayor cuantía que en examen previo. Ha aparecido derrame pleural bilateral leve, de mayor cuantía a izquierda. No se observa neumotórax. Aorta torácica mide 30 mm. El tronco de la arteria pulmonar mide 28 mm. Ateromatosis cálcica de arco aórticos, troncos supraaórticos y arteras coronarias. Corazón de tamaño normal. No se observa derrame pericárdico. Drenajes tubulares en esófago torácico y región paraesofágica derecha distal sin variaciones de posición. Vía venosa central yugular derecha con extremo distal en vena cava superior. Defecto de llene lineal endoluminal en vena yugular interna derecha, que pudiera corresponder a pequeño trombo. Corchetes metálicos en plano cutáneo cervical izquierdos.

Impresión diagnóstica:
Condensación y atelectasia del lóbulo inferior izquierdo, de mayor cuantía que en examen previo. Derrame pleural bilateral leve. Posible trombosis parcial de vena yugular interna derecha. Tubo traqueal en posición baja. Resto del estudio sin variación significativa.